TC de tórax

Antecedentes:
Sospecha de enfermedad pulmonar difusa.

Hallazgos:
Vía aérea principal permeable. No se observa focos de condensación ni nódulos de carácter sospechoso. Banda atelectásica lingular. Quiste subpleural aislado aéreo de 7 mm en el lóbulo inferior derecho, inespecífico. No se observan signos de enfermedad intersticial. Glándula tiroides levemente aumentada de tamaño, con pequeños nódulos hipodensos. Grandes vasos mediastínicos permeables y de calibre normal. Corazón de tamaño normal, no se observa derrame pericárdico, tampoco derrame pleural. Pequeña hernia diafragmática posterior derecha con contenido adiposo, sin signos de complicación. Sin lesiones óseas de carácter destructivo. Pequeña hernia hiatal por deslizamiento. Imagen focal hipodensa de 5 mm en el bazo, inespecífica.

Impresión diagnóstica:
Bocio leve. Pequeña hernia hiatal.